Tomografía computada de tórax

Hallazgos:
Tráquea y bronquios principales permeables. Pulmones poco insuflados. Banda atelectásica en lóbulo medio, y pequeños focos de fibrosis paravertebral en relación a osteofitos. Nódulo subpleural de rebordes levemente espiculados en la región medial del lóbulo inferior derecho, de aproximadamente 8 mm. La aorta y la arteria pulmonar son de calibre normal, discreta calcificación aórtica y coronaria. Corazón de tamaño normal.

Impresión diagnóstica:
Pequeña opacidad nodular periférica del lóbulo inferior derecho, podría ser de origen inflamatorio, se sugiere controlar en 4 a 6 semanas y de persistir considerar una lesión sospechosa.